Tomografía computada de tórax

Hallazgos:
Árbol traqueo bronquial principal permeable. Moderado enfisema centrolobulillar y paraseptal difuso. Nódulos pulmonares sin cambios significativos, los que se ubican en: - Segmento apical del lóbulo superior derecho, de 4 mm (imagen 49). - Segmento superior del lóbulo inferior izquierdo, de 4 mm (imagen 51). - Segmento de lateral del lóbulo medio, de 3 mm (imagen 117). - Segmento anterior del lóbulo superior derecho, paracisural, de 3 mm (imagen 87). No han aparecido nuevos nódulos. No se observa focos de condensación. Superficies pleurales y pericardio sin alteraciones. Corazón de tamaño normal. Grandes vasos mediastinicos de trayecto y calibre normal. Ateromatosis cálcica aórtica. Prominencia de linfonodo paratraqueal inferior derecho, hasta 9 mm, e hiliar derecho, hasta 10 mm, sin cambios. Cambios degenerativos en columna dorsal, con algunas imágenes escleróticas en cuerpos vertebrales, sin cambios.

Impresión:
Nódulos pulmonares bilaterales, inespecíficos, sin cambios respecto a estudio previo. Moderado enfisema pulmonar. Ateromatosis cálcica aórtica.